Tomografía computada de tórax
Hallazgos: Vía aérea principal permeable. Engrosamiento difuso leve de las paredes bronquiales. Bronquiectasias quísticas en los segmentos basal posterior del lóbulo inferior izquierdo, basal lateral del lóbulo inferior derecho y en la língula. No se identifica nódulos pulmonares de carácter sospechoso. Escaso enfisema pulmonar paraseptal y centrolobulillar. Superficie pleural lisa, sin derrame. Grandes vasos mediastínicos permeables, con placas de ateroma aórticas parcialmente calcificadas. La vena yugular interna derecha es pequeña y no se contrasta. Corazón de tamaño conservado. Extensa calcificación del anillo mitral y calcificaciones en arterias coronarias. No se observa adenopatías. Tiroides aumentada de tamaño, con numerosos nódulos bilaterales. Reservorio de quimioterapia en región pectoral derecha, con extremo distal de catéter en vena cava superior. No se identifica lesiones óseas destructivas.
Impresión diagnóstica: Sin evidencias de diseminación secundaria torácica. Bronquiectasias bilaterales. Ateromatosis aortocoronaria. Bocio nodular. Signos de trombosis venosa crónica yugular interna derecha. Mínimo enfisema pulmonar.